Hallazgos: Arbol traqueo bronquial principal permeable. Las estructuras vasculares mediastínicas no presentan alteraciones. No se observan linfonodos mediastínicos aumentados de tamaño. No se observa nódulos pulmonares. Cámaras cardíacas de tamaño normal.
Impresión diagnóstica: Examen sin hallazgos patológicos significativos.